Hallazgos:
Tráquea y bronquios permeables, de calibre conservado. Parénquima pulmonar de estructura normal, sin focos de condensación ni nódulos mayores de 3 mm. Enfisema pulmonar centrolobulillar leve. Bandas atelectásicas basales bilaterales, subsegmentarias. Grandes vasos de trayecto y calibre conservado. Placas de ateroma calcificadas en la pared aórtica y en arterias coronarias. Silueta cardiaca de tamaño normal. Pericardio sin alteraciones. Linfonodos hiliares y mediastínicos normales. Aplastamiento parcial del cuerpo vertebral dorsal inferior con esclerosis.

Impresión diagnóstica:
Enfisema pulmonar. Bandas atelectásicas subsegmentarias basales. Ateroesclerosis aórtica y de arterias coronarias.